Tomografía computada de tórax
Hallazgos: Tráquea y bronquios fuentes derecho e izquierdo permeables. Atelectasias subsegmentarias en lóbulo inferior derecho y condensación - atelectasia casi completa del lóbulo inferior izquierdo. Se asocian a ausencia de representación de bronquios segmentarios, principalmente izquierda, los que impresionan estar ocupados en gran parte por material denso. No se observan nódulos de aspecto sospechoso. Leve derrame pleural izquierdo. No se observa derrame pleural derecho. Grandes vasos mediastínicos de trayecto y calibre normales. Aumento de densidad nodular en mediastino anterior con aspecto de hiperplasia tímica. Adenopatías mediastínicas paratraqueales y subcarinales de hasta 10 mm. Esqueleto torácico sin evidencia de lesión ósea traumática ni destructiva.
Impresión: Condensacion en lobulo inferior izquierdo compatible con neumonía por aspiración Derrame pleural izquierdo. Hiperplasia tímica. Adenopatías mediastínicas, inespecíficas.